TC DE TÓRAX
DESCRIPCIÓN DE HALLAZGOS: Árbol tráqueo-bronquial principal permeable. Pulmones bien insuflados, sin imágenes de condensación. Nódulo sólido de 4 mm en segmento lateral de lóbulo medio derecho (imagen 75). Se observa otros pequeños nódulos menores de 3 mm. Grandes vasos mediastínicos de trayecto y calibre normal. No se observa derrame pleural. No se observa linfonodos mediastínicos aumentados de tamaño. Corazón de tamaño normal. Esófago yeyuno anastomosis.
IMPRESIÓN: Pequeño nódulo pulmonar de naturaleza indeterminada